Tomografía computada de tórax

Hallazgos:
Árbol traqueobronquial principal permeable. Nódulo de 3 mm basal posterior izquierdo de 3 mm, sin cambios. (Imagen 202). El nódulo sólido de 6 mm en el segmento basal lateral del lóbulo inferior derecho (imagen 233), actualmente muestra patrón de calcificación benigno y otro nódulo del segmento posterior del lóbulo superior derecho (Seríe 2, imagen 118) presenta leve disminución de tamaño, con un diámetro actual de 4 mm. Nódulo sólido calcificado de 4 mm en el segmento apicoposterior (imagen 115), benigno. No se observan focos de condensación. Ha aparecido una opacidad alargada y aplanada en vidrio esmerilado en el lóbulo medio de 9 mm (Serie 2, Imagen 172), inespecífica.No han aparecido nuevos nódulos pulmonares. Superficies pleurales y pericardio sin alteraciones. Grandes vasos mediastínicos de trayecto calibre normal. Placa de ateroma calcificada del arco aórtico sin cambios. Corazón de tamaño normal. No se observan linfonodos mediastínicos mayores de 10 mm. En situación paravertebral izquierda adyacente a los cuerpos y apófisis tranversas de T2 y T4, persiste sin cambios la lesión fusiforme con densidad de partes blandas y aparente ausencia de realce si se compara con estudio previo y que no muestra signos de invasión local. Esqueleto torácico sin lesiones traumáticas ni destructivas. Pequeño foco de enostosis escapular derecho. Aumento del tejido glandular mamario bilateral, algo mayor que en estudio previo. Esplenomegalia con múltiples lesiones esplénicas hipodensas, que al comparar con estudios previos desde el año 2017 han aumentado en número y tamaño. de naturaleza indeterminada. También el bazo muestra aumento de su tamaño de forma progresiva, actualmente mide 12,7 cm.. Hígado aumentado de tamaño y de aspecto globuloso. Disminución del tamaño renal bilateral,

Impresión diagnóstica:
Nódulo sólido basal posterior izquierdo estable. Restantes nódulos pulmonares, con algunas características que sugieren benignidad. Lesión paravertebral izquierda, sin cambios. Ateromatosis aórtica. Esplenomegalia, con múltiples lesiones hipodensas que han aumentado en número y tamaño. Pudieran tener un origen neoplásico. Signos de nefropatía bilateral.